INFORME DE TC DE TÓRAX

HALLAZGOS:
Examen técnicamente adecuado, con buena opacificación de la arteria pulmonar y sus ramas. Se observan múltiples defectos de llene en el árbol arterial pulmonar en todas las ramas segmentarias a derecha, para segmento anterior del lóbulo superior izquierdo, língula y segmentos basales pulmonares izquierdos, compatibles con trombos agudos. Tronco de la arteria pulmonar de 28 mm de diámetro. Cámaras cardiacas de tamaño conservado, con relación VD/VI < 1. Grandes vasos mediastínicos sin alteraciones. Ateromatosis aórtica. No se observa linfonodos mediastínicos aumentados de tamaño. Superficies pleurales y pericardio sin alteraciones. Árbol traqueo-bronquial principal permeable. Pulmones sin imágenes de condensación ni nódulos mayores de 5 mm. Atelectasias subsegmentarias basales izquierdas. Esqueleto torácico sin lesiones destructivas ni infiltrativas evidentes.

IMPRESIÓN:
Tromboembolismo pulmonar bilateral de aspecto agudo, sin elementos de sobrecarga ventricular actual ni hipertension pulmonar. Finas bandas atelectasicas en base izquierda.